Informe de TC de tórax

Hallazgos:
Vía aérea central permeable. Pulmones adecuadamente insuflados, atelectasia subsegmentaria en bases pulmonares. No hay alteración de la pleura, ni pericárdico. Corazón de tamaño normal, grandes vasos mediastino de calibre y trayecto conservados. Ateromatosis con placas parcialmente calcificadas a nivel del arco aórtico y segmento descendente aorta torácica. No se demostró adenopatías hiliares, ni mediastínicas. Incidentalmente se aprecia nódulos tiroideos parcialmente calcificados. No se evidencia lesión ósea destructiva.

Impresión:
Sin evidencia de diseminación torácica. Ateromatosis aórtica. Nódulos tiroideos.